TC de tórax

Hallazgos:
Tráquea y bronquios principales permeables. Campo pulmonar derecho disminuido de volumen, presenta área tumefacta hipodensa compatible con una masa central del lóbulo medio, que determina alteración del contorno de la vena pulmonar superior derecha, así como la ausencia de representación de la rama lobar de la arteria pulmonar. El resto del campo pulmonar derecho presenta engrosamiento de septos interlobulillares, y área de consolidación mal delimitada segmentos basales de lóbulo inferior. Realce lineal de la hojas pleurales a derecha, con leve cantidad de derrame y algunas burbujas en la cavidad pleural correspondiente. La aorta y arteria pulmonar presentan calibre conservado. Adenopatía sub aórtica con centro necrótico, de 12 mm. Tubo de pleurostomía intercostal derecha con extremo distal a nivel del aspecto posterior del seno costofrénico, con moderada cantidad de líquido en su trayecto. Nódulo en el tejido adiposo epipericárdico derecho, que probablemente corresponda adenopatía de diámetro de 14 mm.

Impresión diagnóstica:
Leve cantidad de derrame y burbujas de gas en espacio pleural derecho, asociado a imagen de masa central del lóbulo medio con invasión de la vena pulmonar asociada. Consolidación parcial del lóbulo inferior derecho. Adenopatías mediastínicas y epipericárdica derecha. Engrosamiento septal del campo pulmonar derecho que plantea linfangitis.